Tomografía computada de tórax

Hallazgos:
Adecuado contraste de la arteria pulmonar y sus ramas principales, pero marcado artefacto de movimiento respiratorio, lo que degrada la calidad estudio. En estas condiciones, no se observa defectos de llene sugerentes de trombos. Corazón de tamaño aumentado, con calcificación parcial de la válvula aórtica y aumento de grosor de las paredes del VI. Pericardio sin alteraciones. Extensas calcificaciones en arterias coronarias. Grandes vasos mediastínicos de trayecto y calibre normales. Tronco de la arteria pulmonar de calibre normal, mide 28 mm. Placas de ateroma calcificadas en aorta y vasos supraaórticos, con disminución de calibre mayor de 50% en el origen de la arteria subclavia izquierda. Árbol traqueo-bronquial principal permeable. Opacidades parcheadas en vidrio esmerilado, más confluentes en el segmento apical del lóbulo superior derecho y lóbulo superior izquierdo, especialmente en la língula. Leve enfisema paraseptal. Opacidad nodular de 15 mm en el segmento apical del lóbulo inferior izquierdo. Leve derrame pleural izquierdo y laminar derecho. No se observa linfonodos mediastínicos mayores a 10 mm. Hernia hiatal, con ascenso del fondo gástrico al tórax. Espondilosis dorsal multisegmentaria, con aplastamiento del cuerpo vertebral de L1 y signos de fractura del cuerpo vertebral L2.

Impresión:
Sin evidencias de tromboembolismo pulmonar. Opacidades en vidrio esmerilado pulmonares bilaterales, que pueden ser de origen infeccioso. Opacidad nodular focal del lóbulo inferior izquierdo, de naturaleza indeterminada. Leve derrame pleural izquierdo laminar derecho. Ateromatosis de la aorta, arterias coronarias y vasos supraaórticos. Cardiomegalia e hipertrofia ventricular izquierda. Fractura del cuerpo vertebral de L2, acuñamiento de L1 y espondilosis multisegmentaria. Hernia hiatal. Leve enfisema pulmonar.